Descripción de hallazgos: Árbol traqueo-bronquial principal permeable. Pequeños divertículos traqueales. No se observan imágenes de condensación. Pequeño nódulo en la língula de 3 mm (imagen 156) y otro en el lóbulo inferior izquierdo (imagen 238) Nódulo calcificado en segmento apical del lóbulo inferior izquierdo de 3 mm. Pequeños nódulos centrolobulillares y patrón de árbol en brote en segmento basal posterior del lóbulo inferior izquierdo, asociado a engrosamiento de las paredes bronquiales. Moderado enfisema centrolobulillar y paraseptal en los lóbulos superiores. Superficies pleurales y pericardio sin alteraciones. Corazón de tamaño levemente aumentado. Ateromatosis cálcica de arterias coronarias. Grandes vasos mediastínicos de trayecto y calibre normales. Ateromatosis mixta del arco aórtico y aorta descendente. No se observan linfonodos mediastínicos aumentados de tamaño. Esqueleto torácico sin lesiones traumáticas ni infiltrativas evidentes. Tiroides aumentada de tamaño, heterogénea con nódulos de hasta 20 mm.
Impresión: Pequeños nódulos pulmonares izquierdos de aspecto inespecífico. Foco de bronquiolitis infecciosa en el lóbulo inferior izquierdo. Moderado enfisema pulmonar. Ateromatosis aorto- coronaria. Bocio nodular. Evaluar en forma dirigida.